Tomografía computada de tórax
Hallazgos: Obs atelectasia. Hallazgos. Tráquea permeable. Atelectasia completa del lóbulo medio, el bronquio principal de dicho lóbulo está de paredes engrosadas y presenta ocupación completa por contenido hipodenso. No se observa imágenes sugerentes de cuerpo extraño hiperdenso. No se observa focos de condensación ni nódulos pulmonares de morfología sospechosa. Leve enfisema pulmonar paraseptal. Superficie pleural lisa, sin derrame. Grandes vasos mediastínicos permeables y calibre normal. Corazón de tamaño normal, no se observa derrame pericárdico. Tampoco se identifica linfonodos mediastínicos medio de 10 mm. Sin lesiones óseas de carácter destructivo. Lesión focal hepática de 14 mm en el segmento VIII, con estructura vascular periférica, puede corresponder a hemangioma, otra pequeñas lesiones hipodensas de aspecto quístico. Leve engrosamiento de la glándula suprarrenal izquierda.
Impresión: Atelectasia del lóbulo medio, con signos de obstrucción bronquial por contenido hipodenso. Se sugiere estudio endoscópico. Mínimo enfisema pulmonar.